TC de tórax

Hallazgos:
Traquea y bronquios permeables y de calibre conservado. Secreciones en la traquea. Opacidades reticulares en el lóbulo superior derecho, posiblemente secuelas actínicas, sin cambios al comparar con estudio anterior. Opacidades hipoventilatorias basales bilaterales. El nódulo subpleural del hemitórax izquierdo visualizado en estudio previo ya no se observa. Persisten algunos engorsamientos nodulares pleurales pequeños no específicos. Se compararon los nódulos ubicados en los siguientes segmentos (medida previa en paréntesis) · Apical del lóbulo superior izquierdo: 6 mm. (6 mm.) · Língula: 6 mm. (6 mm.) · Lingular inferior: 5 mm. (5 mm.) · Segmento posterior del lóbulo inferior izquierdo parcialmente visible en este estudio, no comparable. No han aparecido otros nódulos. Grandes vasos de configuración normal. El tronco de la arteria pulmonar mide 32 mm. Corazón de tamaño normal. Linfonodos mediastínicos sin alteración. Mastectomía derecha.

Impresión:
Nódulos pulmonares estables. Regresión de la lesión nodular periférica izquierda visible en Tomografía previa. Opacidades reticulares derechas compatibles con secuelas actínicas. Aumento de calibre de la arteria pulmonar.